Informe de TC de tórax
Hallazgos: Árbol traqueo bronquial principal permeable. Enfisema paraseptal hacia ambos lóbulos superiores. Engrosamiento septal bibasal con áreas de vidrio esmerilado y tenue retículo. Tenues opacidades de distribución centrolobulillar en ambos campos pulmonares. Nódulo de 5 mm en lóbulo medio (imagen 210) No se observan focos de condensación ni derrame pleural. Corazón de tamaño normal. Pericardio sin alteraciones. Grandes vasos mediastínicos de trayecto y calibre conservados. Ateromatosis cálcica aórtica y de arterias coronarias. No se observan linfonodos mediastínicos mayores a 10 mm. No se observan lesiones óseas traumáticas ni destructivas en el esqueleto óseo torácico. Lesión de estirpe lipomatosa en la región anterolateral izquierda de 7 y 8 cm de diámetro, adyacente.
Impresión diagnóstica: Enfisema pulmonar. Signos de leve edema intersticial. Leve reticulado subpleural específico. Nódulo basal derecho, inespecífico. Ateromatosis aorto-coronaria. Lesión de estirpe lipomatosa torácica izquierda.